TC de tórax
Hallazgos: Árbol traqueo-bronquial principal permeable. Pulmones adecuadamente insuflados, sin imágenes de condensación. Enfisema centrolobulillar en ambos campos pulmonares, que respeta las bases. Pequñas densidades centrolobulillares mal definidas de prodominio en ambos lóbulos superiores, posiblemente en contexto de tabaquismo. Bronquiectasias por tracción de lobulo medio secundarias a atelectasia cicatricial subsegmentaria. Nódulo sólido de 4 mm en el lóbulo superior (imagen 83) Superficies pleurales y pericardio sin alteraciones. Corazón de tamaño normal. Grandes vasos mediastínicos de calibre y trayecto normales. Ateromatosis aórtica. No se observan linfonodos mediastínicos aumentados de tamaño. Hernia hiatal por deslizamiento, con ascenso del fondo gástrico. Esqueleto torácico sin lesiones traumáticas ni destructivas. Cambios degenerativos en columna dorsal.
Impresión diagnóstica: Hernia hiatal por deslizamiento. Enfisema pulmonar. Bronquiectasias por tracción en el lóbulo medio. Nódulo pulmonar sólido de aspecto indeterminado. Ateromatosis aórtica.